Tomografía computada de tórax

Hallazgos:
Árbol tráqueo-bronquial principal permeable. Grandes vasos mediastínicos de trayecto y calibre normal. Se observa nacimiento de carótida común izquierda desde tronco arterial braquiocefálico como variante anatómica. Pulmones bien insuflados, sin imágenes de condensación ni nódulos. No se observa derrame pleural. Leve engrosamiento pleural derecho, sin cambios respecto a examen previo del 15/03/12. No se observa linfonodos mediastínicos aumentados de tamaño. Corazón de tamaño normal.

Impresión diagnóstica:
Leve engrosamiento pleural derecho de aspecto secuelar.